TC de tórax
Hallazgos: Examen técnicamente adecuado, con buena opacificación de la arteria pulmonar y sus ramas. No se observan defectos de llene en el árbol arterial pulmonar compatibles con trombos. Tronco de la arteria pulmonar de 40 mm de diámetro. Cámaras cardiacas de tamaño aumentado, con relación VD/VI < 1. Ateromatosis de arterias coronarias. Pericardio sin alteraciones. Grandes vasos mediastínicos de calibre conservado. Ateromatosis aortica y de vasos supraaórticos. No se observan linfonodos mediastínicos aumentados de tamaño. Derrame pleural izquierdo laminar. Árbol traqueo-bronquial principal permeable. Opacidades reticulares bibasales y escaso panal de predominio inferior. Sin imágenes de condensación ni nódulos. Esqueleto torácico sin lesiones traumáticas ni infiltrativas evidentes.
Impresión: Examen sin evidencias de tromboembolismo pulmonar. Signos de hipertensión pulmonar. Derrame pleural izquierdo laminar. Cardiomegalia leve. Signos de enfermedad intersticial inicial. Ateromatosis aortica, vasos supraaorticos y arterias coronarias.